Descripción de hallazgos:
Remanente tímico acorde con la edad del paciente. Arbol traqueobronquial permeable. Estructuras vasculares mediastínicas sin alteraciones. No observo linfonodos mediastínicos aumentados de tamaño. Corazón de tamaño normal. Pulmones bien insuflados. No observo nódulos pulmonares. No observo derrame pleural. Se observa una fractura en el arco posterior de la 10° costilla derecha, parcialmente desplazada. No se observa neumotórax, ni contusión pulmonar asociada.

Impresión diagnóstica:
Fractura del arco costal posterior de la 10° costilla derecha. Resto del examen sin alteraciones.